Informe de TC de tórax
Descripción de hallazgos: Árbol tráqueo bronquial principal permeable. Leve engrosamiento bronquial bilateral. En el lóbulo medio derecho se observan leves cambios cicatriciales e imágenes de aspecto quístico compatibles con bronquiectasias. En el segmento basal lateral del lóbulo inferior derecho se observa un nódulo (imagen 31), en vidrio esmerilado de 8 mm. y una opacidad nodular muy tenue el LSI de 7 mm (Im 20). No se observan focos de condensación o signos de enfermedad intersticial. Superficies pleurales y pericardio sin alteraciones. Corazón de tamaño normal. Aorta elongada con calcificaciones parietales. El tronco de la arteria pulmonar mide 25 mm. No se observan linfonodos mediastínicos mayores de 10 mm. Espondilosis dorsal. Alteración de la morfología del riñón derecho con una lesión cortical hipodensa que se sugiere estudiar dirigidamente.
Impresión diagnóstica: Leves cambios cicatriciales asociados a bronquiectasias en lóbulo medio. Pequeños nódulos subsólidos de naturaleza indeterminada. Se sugiere control en 3 meses. Aterosclerosis aórtica y coronaria. Lesión focal cortical renal derecha que se sugiere estudiar dirigidamente.